Informe de TC de tórax
Hallazgos: Vía aérea principal permeable. Los nódulos pulmonares solidos en control no presentan cambios, algunos de ellos calcificados. Los nódulos subsolidos del lóbulo inferior izquierdo persisten y uno de ellos (imagen 67) presenta discreto aumento de tamaño. Ambos son sub solidos mixtos, con componente solido central mayor de 5 mm. Imágenes quísticas pulmonares bilaterales, la mayor de 30 mm en la cisura mayor izquierda. No se observa derrame pleural ni neumotórax. Grandes vasos mediastínicos de calibre normal. Corazón de tamaño normal. Linfonodos mediastínicos de tamaño conservado. Tejido con densidad de partes blandas en el mediastino anterior, por delante de la arteria subclavia izquierda, sin cambios. Hernia hiatal por deslizamiento. .
Impresión diagnóstica: Nódulos mixtos persistentes, sospechosos de lesiones neoplásicas. Quistes pulmonares, sin cambios. Nodulos solidos pulmonares estables en tamaño, de naturaleza indeterminada y otros calcificados de aspecto benigno.